INFORME DE TC DE TÓRAX

DESCRIPCIÓN DE HALLAZGOS:
Vía aérea central permeable. Algunas bronquiectasias en lóbulos inferiores y en língula. No se observa imágenes de condensación. Bandas atelectásicas bibasales y en língula. Nódulo pulmonar sólido de 14 mm en el segmento anterior del lóbulo superior derecho (imagen 100) y otro nódulo sólido de 4 mm en el segmento superior de la língula (imagen 137), sin cambios. No han aparecido nuevos nódulos. Superficies pleurales sin alteraciones. Corazón de tamaño normal. No se observa derrame pericárdico. Grandes vasos mediastínicos de trayecto calibre normales. Leve ateromatosis mixta del arco aórtico y aorta descendente. Adenopatía prevascular de 7 mm inespecífica, sin cambios. Nódulo calcificado mamario izquierdo de 6 mm. No se observa lesiones óseas traumáticas ni infiltrativas ni evidentes en esqueleto torácico. Cambios degenerativos multisegmentarios en columna dorsal. Pequeña hernia hiatal por deslizamiento sin signos de complicación.

IMPRESIÓN:
Nódulo pulmonar del lóbulo superior derecho estable. Adenopatía prevascular inespecífica, sin cambios. Resto del estudio sin nuevos hallazgos.